TC de tórax
Hallazgos: Árbol traqueo bronquial principal permeable. Parénquima pulmonar de estructura normal, sin focos de condensación ni nódulos. Bulas apicales bilaterales. Superficies pleurales sin alteraciones. No se observa derrame pleural. Grandes vasos mediastínicos sin alteraciones. Corazón de tamaño normal. Pericardio sin alteraciones. Linfonodos mediastínicos de tamaño normal. Esqueleto toráxico sin alteraciones. Ginecomastia bilateral. Varices en torno a esófago distal.
Impresión: Leve enfisema apical bilateral. Varices esofagicas.